TC de tórax
Descripción de hallazgos: Árbol tráqueo-bronquial principal permeable. No se identifican focos de condensación, ni nódulos pulmonares sospechosos. No observo derrame pleural. Finas bandas atelectásicas basales izquierdas Grandes vasos mediastínicos de calibre y trayecto normal. Silueta cardíaca de tamaño normal No se identifican masas o adenopatías mediastínicas. No se identifican lesiones óseas torácicas destructivas.
Impresión: Examen sin hallazgos significativos.